Descripción de hallazgos: En la cavidad con contenido aéreo de lóbulo superior izquierdo ha aparecido una imagen nodular con densidad partes blandas adherida a su pared, de aproximadamente 7 mm.. Patología de la vía aérea caracterizada por bronquiectasias bilaterales y patrón de atenuación en mosaico. Densidades lineales y nodulares de aspecto cicatricial en ambos pulmones, particularmente en lóbulos superiores. Pequeños nodulos pulmonares calcificados. Corazón de tamaño normal. Pericardio fino. No se observa linfonodos mediastínicos aumentados de tamaño. Trronco de la arteria pulmonar de calibre normal. Stent en vena subclavia derecha.
Impresión diagnóstica: Imagen sugerente de micetoma en lesión cavitada del lóbulo superior izquierdo. Bronquiectasias bilaterales y signos sugerentes de bronquiolitis constrictiva.